Hallazgos:
Árbol traqueo-bronquial principal permeable. Pulmones adecuadamente insuflados. Condensación del segmento apical y posterior del lóbulo superior derecho, segmento superior y basal posterior del lóbulo inferior. Áreas de relleno alveolar y atenuación en vidrio esmerilado, con menor expansión de segmentos basales de ambos lóbulos inferiores. Laminar derrame pleural derecho. Pericardio sin alteraciones. Corazón de tamaño normal. Grandes vasos mediastínicos de trayecto y calibre normales. Vía venosa derecha en vena cava superior. No se observan linfonodos mediastínicos aumentados de tamaño. Esqueleto torácico sin lesiones.

Impresión:
Hallazgos compatibles con neumonia multilobar de predominio derecho, asociado a derrame pleural laminar ipsilateral.